Hallazgos:
Árbol traqueo-bronquial principal permeable. Pulmones sin focos de condensación ni nódulos sospechosos. No se observa signos de enfermedad intersticial. Superficies pleurales y pericardio sin alteraciones. Corazón de tamaño normal. Grandes vasos mediastínicos de trayecto y calibre normales. No se observan linfonodos mediastínicos aumentados de tamaño. Esqueleto torácico sin lesiones óseas traumáticas ni destructivas. Dos imágenes de aspecto quístico en segmento IVa y IVb del hígado, la mayor de 18 mm.

Impresión:
Examen sin hallazgos significativos.